Antecedente: Neumonía asociada a la atención de salud, trasplante. Hallazgos Vía aérea central permeable, leve irregularidad de la tráquea subglótica, probablemente granuloma en sitio de traqueostomía previa. Pulmones poco insuflados. Extensos focos de condensación que comprometen los segmentos basales de ambos lóbulos inferiores mayor a izquierda, y segmento inferior de la língula, no presentes en estudio previo, no observo cavitación. Opacidades centrolobulillares en vidrio esmerilado en segmento superior del lóbulo inferior izquierdo y lóbulo superior derecho, de aspecto inflamatorio. Corazón, grandes vasos mediastínicos de calibre y configuración habituales. No observo adenopatías mediastínicas. En imagen de abdomen superior se aprecia hepatoesplenomegalia y leve ascitis perihepática.
IMPRESIÓN: Extensos focos neumónicos de predominio en lóbulos inferiores, con focos de bronquiolitis exudativa adyacente.